TC de tórax

Hallazgos:
Árbol tráqueo-bronquial principal permeable. Pulmones sin imágenes de condensación. Nódulo adosado a la cisura menor, compatible con un linfonodo. No se observa derrame pleural. No se observa linfonodos mediastínicos aumentados de tamaño. Corazón de tamaño normal. Válvula aórtica protésica. Grandes vasos mediastínicos de trayecto y calibre normal. Alambres epicárdicos derechos (2) abandonados, uno de ellos con extremo en el tejido celular subcutáneo. Alambres de esternotomía indemnes y continuos. Lesiones hepáticas de aspecto quístico, la mayor de ellas mide hasta 49 mm. Vesícula parcialmente distendida, de pared fina y con un cálculo calcificado de 4 mm.

Impresión:
Válvula aórtica protésica. Colelitiasis. Múltiples quiste hepáticos de aspecto simple.